Hallazgos: Árbol traqueo-bronquial principal permeable. No se observan focos de condensación. Nódulo de 3 mm en la periferia del lóbulo medio (imagen 164). Superficies pleurales y pericardio sin alteraciones. Corazón de tamaño normal. Grandes vasos mediastínicos de trayecto y calibre normales. No se observan linfonodos hiliares ni mediastínicos aumentados de tamaño. Esqueleto torácico sin evidencia de lesiones traumáticas ni destructivas. Leves cambios degenerativos de la columna dorsal.
Impresión: Pequeño nódulo pulmonar derecho, inespecífico.